TC de tórax

Hallazgos:
Árbol traqueo-bronquial principal permeable. Pulmones adecuadamente insuflados, sin imágenes de condensación. Nódulos calcificados bilaterales, benignos. No se observa nódulos de carácter sospechoso. Leve engrosamiento del intersticio axial y algunas opacidades parcheadas centrales en vidrio esmerilado, especialmente en los lóbulos superiores. Cisura accesoria en el lóbulo superior izquierdo, con un área de menor calibre de los vasos. Leve enfisema pulmonar paraseptal. Superficies pleurales y pericardio sin alteraciones. Corazón de tamaño normal, sin embargo, presenta imagen lineal hipodensa subendocárdica difusa en el VI, con adelgazamiento y balonamiento apical. Calcificación del anillo mitral. Cambios de cirugía de revascularización miocárdica. Extensas placas de ateroma calcificadas y no calcificadas aórticas y en troncos supraaórticos varias de superficie irregular. Trombosis completa del segmento visible de la arteria vertebral izquierda, que, como variante, nace del arco aórtico. Dos aneurismas saculares parcialmente trombosados de la aorta torácica, uno a la altura de la vena pulmonar superior izquierda, de diámetro máximo 37 mm y otro en la aorta supradiafragmática con diámetro máximo de 47, este último contacta y comprime la cara posterolateral derecha del esófago distal. No se observan signos de rotura. Catéter venoso central izquierdo con extremo distal en vena cava superior. Imagen hipodensa adherida a la pared de la vena yugular interna izquierda. No se observan linfonodos mediastínicos aumentados de tamaño. Esqueleto torácico sin lesiones de aspecto agresivo. Suturas de esternotomía continuas. Secuela de fractura del séptimo arco costal lateral derecho y fracturas con signos de consolidación avanzada de los arcos anteriores sexto y séptimo izquierdos.

Impresión:
Extensa enfermedad ateromatosa aortocoronaria, con dos aneurismas de aorta torácica descendente parcialmente trombosados y trombosis de la arteria vertebral izquierda. Posible secuela de infarto del VI. Trombo parcialmente oclusivo en vena yugular interna izquierda. Algunos signos de edema pulmonar. Enfisema pulmonar.